TC DE TÓRAX

HALLAZGOS:
Vía aérea principal permeable. No se observa focos de condensación. Nódulo de 4 mm sólido en el segmento superior del lóbulo inferior derecho (imagen 202, previo 3 mm). Nódulo de 2 mm en relación a la cisura menor (imagen 175). Quiste pulmonar de 12 mm en el lóbulo superior derecho, inespecífico, estable. No se observa derrame pleural. Superficie pleural lisa. Grandes vasos mediastínicos permeables y de calibre normal. Reservorio de quimioterapia en hemitórax derecho con extremo distal de catéter en vena cava superior. Corazón de tamaño conservado, sin derrame pericárdico. No se observa adenopatías mediastínicas ni hiliares. Esqueleto torácico sin lesiones infiltrativas.

IMPRESIÓN DIAGNÓSTICA:
Pequeño nódulo pulmonar del lóbulo inferior derecho, de discreto mayor tamaño.